Descripción de hallazgos:
Examen técnicamente adecuado, con buena opacificación de la arteria pulmonar y sus ramas. No se observan defectos de llene en el árbol arterial pulmonar compatibles con trombos. Tronco de la arteria pulmonar de 22 mm de diámetro. Cámaras cardiacas de tamaño conservado, con relación VD/VI < 1. Grandes vasos mediastínicos sin alteraciones. No se observan linfonodos mediastínicos aumentados de tamaño. Superficies pleurales y pericardio sin alteraciones. Árbol traqueo-bronquial principal permeable. Pulmones con opacidades de vidrio esmerilado, parcheadas y bilaterales con leve predominio de éstas en los lóbulos inferiores, de ubicación periféricas como centrolobulillares. Condensación parcheada peribroncovascular del segmento medial y lateral del lóbulo medio. Atelectasias lineales en los lóbulos inferiores, medio y segmentos lingulares del lóbulo superior izquierdo. No se identifican nódulos pulmonares mayores 5 mm de diámetro. Esqueleto torácico sin lesiones.

Impresión:
Compatible con neumonía bilateral multifocal, con patrón inespecífico para neumonía por CoVID 19, por lo que debe incluir éste y otros diagnósticos diferenciales.